Hallazgos:
Examen técnicamente limitado por artefactos de movimiento. Árbol traqueo-bronquial principal permeable. Hipoinsuflación pulmonar. Condensación del segmento superior y basales posterior y lateral del lóbulo inferior izquierdo, con áreas de atenuación en vidrio esmerilado adyacentes. Se observa otro foco de relleno alveolar en el segmento apical del lóbulo superior derecho. Retículo intralobulillar y focos de atenuación en vidrio esmerilado basales derechos, probablemente por hipoinsuflación. Leve derrame pleural izquierdo con componente intracisural. Corazón de tamaño normal. Pericardio sin alteraciones. Calcificaciones coronarias. Grandes vasos mediastínicos de trayecto y calibre normales. Ateromatosis cálcica aórtica y de vasos supra aórticos. Obliteración de la vena cava superior con abundantes colaterales venosas. Linfonodos mediastínicos paratraqueales bilaterales e hiliares izquierdos aumentados de tamaño, hasta 12 mm. Esqueleto torácico sin lesiones traumáticas ni infiltrativas evidentes.

Impresión:
Focos de condensación en lóbulo superior derecho e inferior izquierdo. Derrame pleural izquierdo de leve cuantía. Adenopatías mediastínicas e hiliares izquierdos aumentados de tamaño. Ateromatosis cálcica aorto-coronaria y de vasos supra aórticos. Obliteración de la vena cava superior que puede estar en contexto de trombosis antigua.